HALLAZGOS:
Árbol traqueo-bronquial principal permeable. Signos de enfermedad intersticial pulmonar caracterizada por opacidades reticulares bilaterales corticales, de predominio bibasal, opacidades en vidrio esmerilado y algunas bronquiectasias, con aparente respeto de las áreas subpleurales inmediatas sin cambios significativos respecto a estudio previo. Persisten los nódulos calcificados de hasta 3 mm, en los segmentos apicoposterior del LSI y superior del LII, también sin cambios No se observan linfonodos mediastínicos aumentados de tamaño. Corazón aumentado de tamaño. Pericardio sin alteraciones. Grandes vasos mediastínicos de trayecto normal. El tronco de la arteria pulmonar mide 32mm. Ateromatosis clacificada de aorta y sus ramas coronarias. No se observa derrame pleural. Esqueleto torácico sin lesiones destructivas. Fracturas costales derechas con signos reparativos, algunas no presentes previamente.

IMPRESIÓN DIAGNÓSTICA:
Enfermedad intersticial pulmonar asociada a colagenopatía, sin cambios significativos respecto a estudio previo. Cardiomegalia y signos sospechosos de hipertensión pulmonar sin variaciones. Ateromatosis aortocoronaria.